TC DE TÓRAX

HALLAZGOS:
Árbol traqueo bronquial principal permeable. Numerosos nódulos pulmonares sólidos estables en tamaño, el mayor de 9 mm en segmento posterior del lóbulo inferior izquierdo (imagen 182) . Múltiples linfonodos pulmonares de similares características que en examen previo, los más grandes de 11 mm en la cisura menor derecha (imagen 132) y otro 10 mm adyacentes a la pleura en el lóbulo inferior derecho (imagen 192). Enfisema paraseptal y centrolobulillar bilateral de predominio en los lóbulos inferiores y paraseptal. Foco de atenuación en vidrio esmerilado en el segmento basal posterior del lóbulo inferior derecho. Grandes vasos mediastínicos de calibre y trayecto normales. Corazón de tamaño normal

IMPRESIÓN DIAGNÓSTICA:
Nódulos pulmonares estables en tamaño y morfología. Enfisema pulmonar moderado. Foco de vidrio esmerilado en el lóbulo inferior derecho que podría ser inflamatorio.